Antecedentes: Tumor de GIST de intestino delgado operado y recidivado.
Hallazgos: Tráquea y bronquios permeables, de calibre conservado. Parénquima pulmonar sin focos de condensación ni nódulos sospechosos. Bandas atelectásicas basales izquierdas. No se observa derrame pleural. Grandes vasos del mediastino de trayecto y calibre conservado. Corazón de tamaño normal. Leve cantidad de líquido pericárdico. No se observan linfonodos mediastínicos o hiliares aumentados de tamaño. Cambios degenerativos de columna dorsal.
Impresión diagnóstica: Examen sin hallazgos sugerentes diseminación secundaria en el tórax.